Hallazgos:
Árbol traqueo bronquial principal permeable. No se observan imágenes de condensación. Pequeño nódulo calcificado de 5 mm en segmento basal posterior del lóbulo inferior izquierdo. No se observa derrame pleural ni neumotórax. Grandes vasos mediastínicos de calibre normal. Corazón de tamaño normal. No se observa derrame pericárdico. Linfonodos mediastínicos de tamaño normal. Leve aumento de densidad del tejido adiposo subcutáneo de la región dorsal izquierda, a nivel del 10mo arco costal posterior, inespecífico.

Impresión:
Examen sin hallazgos significativos.